Informe de TC de tórax

Descripción de hallazgos:
Se logra adecuado contraste a nivel de arteria pulmonar y ramas segmentarias. No se observan defectos de llene sugerentes de trombos. Grandes vasos mediastínicos de calibre normal, la aorta ascendente mide 29mm y el tronco de la arteria pulmonar 26mm. Corazón aumentado de tamaño en forma difusa, sin desviación de septo y con relación VD/VI menor a 1. No se observa derrame pericárdico. Árbol tráqueo-bronquial principal permeable. Áreas en vidrio esmerilado de distribución lobulillar, con otras áreas de menor densidad, configurando un aspecto en mosaico difuso. Se asocia a engrosamiento del intersticio axial y septal de predominio basal, sugerentes de congestión. Lóbulo medio disminuido de volumen, asociado a bandas densas de aspecto atelectásico en los segmentos basales de ambos lóbulos inferiores y lingular inferior. No se observa derrame pleural ni neumotórax. Aumento del número y tamaño de los linfonodos mediastínicos, las adenopatías de mayor tamaño son paratraqueal inferior derecha (Grupo IVR), subaórtica (Grupo V) de 14 mm, paraaórtica (Grupo VI) de 13 mm y subcarinal (Grupo VII) de 18 mm. Deformidad del arco anterior de la 5ta costilla derecha y del arco posterior de la 8va costilla derecha, compatibles con fracturas costales antiguas.

Impresión:
Examen negativo para tromboembolismo pulmonar. Aumento de tamaño cardíaco y signos sugerentes de edema pulmonar de origen cardíaco. Adenopatías mediastínicas.